Hallazgos: Tronco de la arteria pulmonar de calibre aumentado (31mm). La evaluación de las ramas intra pulmonares se encuentra limitada por artefacto de movimiento respiratorio (paciente disneica). En estas condiciones no se identifica defectos de llene. El corazón de tamaño normal, sin dilatación del ventrículo derecho. La tráquea y la vía aérea central se encuentran permeables. No hay signos de derrame pleural ni neumotórax. Existe un incremento de las opacidades pulmonares al comparar con estudio previo especialmente del componente en vidrio esmerilado, especialmente en el lóbulo superior derecho y ambos lóbulos inferiores, las opacidades reticulares persisten sin variación. Aorta torácica de calibre normal. Persisten adenopatías mediastínicas sin variación significativa.
Impresión: Sin evidencias de tromboembolismo actual. Extensas opacidades pulmonares en vidrio esmerilado de reciente aparición, como primera posibilidad plantean infección por germen oportunista versus hemorragia alveolar.